Tomografía computada de tórax

Descripción de hallazgos:
Tráquea y bronquios de calibre normal, permeable. No se observan imágenes de condensación. Nódulo pulmonar subpleural de 5 mm en segmento superior del lóbulo inferior izquierdo (imagen 124) y otra pequeña opacidad nodular de 3 mm en segmento anterior del lóbulo superior derecho (imagen 98). Algunas pequeñas opacidades nodulares de morfología poligonal y adosados a las cisuras, que pueden corresponder a linfonodos intrapulmonares. Bandas atelectásicas subsegmentaria en ambas bases pulmonares. Mínimo derrame pleural bilateral, laminar. Cámaras cardíacas de tamaño normal, con relación VD / VI menor de 1. Lesión sólida de 32 mm paracardíaca derecha, sin un claro plano de clivaje con el pericardio, que impresiona realzar en serie angiográfica (no se dispone en fase no contrastada) y una pequeña imagen puntiforme hiperdensa, que puede corresponder a calcificación o a una estructura vascular. No se observa derrame pericárdico. Arteria pulmonar de calibre normal. Defectos de llene tromboembólicos que dilatan levemente y comprometen arterias segmentarias para el lóbulo inferior derecho y arterias subsegmentarias bilaterales en lóbulo medio y ambos lóbulos inferiores. Aorta de 36 mm en su porción tubular ascendente. Placas de ateroma mixtas en cayado aórtico y aorta descendente. Troncos vasculares supraaórticos de calibre normal. No se identifican adenopatías en mediastino. Pequeñas adenopatías retrocrurales de hasta 7 mm. Tiroides aumentada tamaño, con nódulos hipodensos bilaterales de hasta 18 mm a izquierda. No se identifican lesiones óseas infiltrativas. Fracturas en arcos costales anteriores bilaterales, de aspecto reciente y a derecha levemente desplazadas.

Impresión:
Lesión sólida mediastínica anterior derecha de naturaleza indeterminada, no caracterizable en este estudio. Puede corresponder a lesión secundaria. Considerar evaluar con RM de estimarse necesario. Pequeños nódulos pulmonares (2), indeterminados. Tromboembolismo pulmonar segmentario y subsegmentario bilateral de aspecto reciente, sin signos sobrecarga ventricular derecha. Pequeñas adenopatías retrocrurales. Ateromatosis aórtica. Bocio nodular, que se sugiere evaluar con ecografía. Fracturas costales bilaterales, de aspecto reciente.